TC de tórax
Descripción de hallazgos: Árbol tráqueo-bronquial principal permeable. Grandes vasos mediastínicos de trayecto y calibre normal. Pulmones bien insuflados, sin imágenes de condensación. Pequeños nódulos calcificado menor 3 mm en LSD y LSI. No se observa derrame pleural. No se observa linfonodos mediastínicos aumentados de tamaño. Corazón de tamaño normal. En región axilar izquierda, en el espesor del músculo subescapular se observa una lesión de partes blandas ovalada de 5 cm y que presenta densidad grasa compatible con lipoma.
Impresión: Lipoma intramuscular subescapular izquierdo.